Hallazgos: Árbol traqueo bronquial principal permeable. No observo focos de condensación. Pequeño nódulo ovalado de contornos bien definidos de 5 mm (imagen 207) en el segmento basal lateral del LID, con aspecto de linfonodo intrapulmonar. Nódulo de 4 mm en el lóbulo inferior derecho (imagen 148). Nódulo de 3 mm en el lóbulo inferior izquierdo (imagen 189). Fina banda lineal atelectásica basal izquierda. Superficie pleural sin alteraciones. Corazón de tamaño normal. Pericardio sin alteraciones. Grandes vasos mediastínicos de calibre y trayecto conservados. No observo linfonodos mediastínicos aumentados de tamaño. Esqueleto torácico sin lesiones infiltrativas evidentes.
Impresión diagnóstica: Pequeños nódulos pulmonares inespecíficos